Hallazgos: Árbol traqueo-bronquial principal permeable. No se observa focos de condensación. Bandas atelectásicas subsegmentarias apicales bilaterales de aspecto cicatricial. Pequeñas bulas aisladas en lóbulo inferior derecho. Persisten los nódulos pulmonares bilaterales, el mayor de 8 mm en el segmento basal posterior del lóbulo inferior derecho, sin cambios significativos respecto a examen previo. No se observa derrame pleural ni pericardico. Grandes vasos mediastínicos de calibre y trayecto conservados. Corazón de tamaño normal. Linfonodos mediastínicos de tamaño normal. Reservorio de quimioterapia en hemitórax superior izquierdo, con catéter con extremo distal en vena cava superior.
Impresión diagnóstica: Nódulos pulmonares bilaterales de naturaleza indeterminada, sin cambios.